Tomografía computada de tórax
Hallazgos: Examen limitado por artefacto de movimiento. Aorta torácica de calibre y trayecto conservados en todos sus segmentos, con algunas placas de ateroma parcialmente calficadas y algunas ulceradas en la aorta descendente. Tronco de la arteria pulmonar de 23 mm de diámetro. Corazón de tamaño normal. Clips mediastínicos de cirugía de revascularización miocárdica. Linfonodos mediastínicos de tamaño normal. Superficies pleurales y pericardio sin alteraciones. Árbol traqueo-bronquial principal permeable. No se observa imágenes de condensación ni nódulos sospechosos. Atelectasias subsegmentarias bibasales, más acentuadas a derecha. Suturas de esternotomía bien alineadas. Esqueleto torácico sin otras lesiones.
Impresión: Moderada ateromatosis de la aorta torácica, con algunas placas ulceradas en la aorta descendente.